INFORME DE TC DE TÓRAX
HALLAZGOS: Aorta torácica permeable, de calibre y trayecto conservados, sin imágenes sugerentes de disección. Restantes grandes vasos del mediastino también permeables, presentan calibre y trayecto normales. Corazón de tamaño normal. Árbol traqueobronquial principal permeable. Pulmones poco insuflados. Secreciones en algunos bronquios segmentarios para el lóbulo inferior derecho. Opacidades en vidrio esmerilado bilaterales multifocales, de distribución predominantemente peribroncovascular. No se observa derrame pleural ni pericárdico. Linfonodos mediastínicos de tamaño normal. Esqueleto torácico sin lesiones infiltrativas.
IMPRESIÓN: Examen sin evidencias de síndrome aórtico agudo. Compromiso inflamatorio infeccioso de tipo neumonía multifocal. Considerar gérmenes atípicos dentro de las opciones diagnósticas.